TC DE TÓRAX

HALLAZGOS:
Árbol traqueobronquial principal permeable. Leve enfisema centrolobulillar bilateral. Pequeño nódulo calcificado basal derecho. No se identifican focos de condensación ni nódulos sospechosos. Superficies pleurales lisas. No hay evidencias de derrame pleural ni neumotórax. Corazón de tamaño normal. Grandes vasos del mediastino de calibre normal. Arteria subclavia derecha aberrante, como variante anatómica. Ateromatosis coronaria calcificada. Linfonodos mediastínicos de tamaño normal. Aumento volumen de la glándula tiroides. Esqueleto torácico sin lesiones traumáticas ni destructivas.

IMPRESIÓN:
Leve enfisema pulmonar. Bocio.